Informe de TC de tórax

Hallazgos:
Se obtuvo buena representación del tronco y las ramas de la arteria pulmonar. No se observan defectos de llenado sugerentes de trombos en arteria pulmonar y ramas principales. Calibre del tronco de la arteria pulmonar alcanza 2,3 cm. La relación entre el diámetro del ventrículo derecho y el ventrículo izquierdo es menor a 1. No se observa derrame pericardico. Aorta y ramas principales permeables, con calcificaciones parietales. No se observa derrame pleural ni linfonodos mediastínicos mayores de 10 mm de diámetro. A nivel del parénquima pulmonar no observo focos de condensación. Pequeños focos de “árbol en brote” en ambas bases pulmonares, algo mas confluentes a izquierda. Leve engrosamiento peribroncovascular bilateral.

Impresión:
Examen negativo para TEP. Pequeñas opacidades bibasales que se corresponden con enfermedad de la vía aérea pequeña. Ateromatosis calcica de la aorta.